TOMOGRAFÍA COMPUTADA DE TÓRAX
DESCRIPCIÓN DE HALLAZGOS: Árbol tráqueo-bronquial principal permeable. Pulmones bien insuflados, sin imágenes de condensación ni nódulos. No se observa derrame pleural. Grandes vasos mediastínicos de trayecto y calibre normal. Tronco de arteria pulmonar mide 25 mm. Corazón de tamaño normal. No se observa linfonodos mediastínicos aumentados de tamaño.
IMPRESIÓN: Examen sin evidencias de diseminación secundaria intra torácica.